INFORME DE TC DE TÓRAX
DESCRIPCIÓN DE HALLAZGOS: Derrame pleural bilateral mayor a derecha sin evidente engrosamiento de las hojas pleurales. No se observan focos de condensación ni nódulos pulmonares sospechosos. Corazón aumentado de tamaño a expensas de las cavidades izquierdas. Ateroesclerosis aórtica. Linfonodos mediastínicos normales. Metástasis óseas difusas.